Hallazgos:
Adecuada opacificación de la arteria pulmonar y sus ramas. No se observan defectos de llene en el árbol arterial pulmonar compatibles con trombos. Cámaras cardíacas de tamaño conservado, con relación VD VI menor a 1. Tronco de la arteria pulmonar de calibre normal, mide 22 mm. Aorta torácica de trayecto y calibre normal. No se observa linfonodos mediastínicos aumentados de tamaño. Leve derrame pericárdico. Leve derrame pleural izquierdo y laminar derecho Artefacto por movimiento respiratorio. Opacidades en vidrio esmerilado en los lóbulos superiores. Atelectasias bibasales. Múltiples fracturas por aplastamiento de los cuerpos dorsales y lesiones osteolíticas en arcos costales, clavículas y escápulas que pueden estar en contexto de mieloma múltiple.

Impresión:
Examen sin evidencia de tromboembolismo pulmonar. Opacidades en vidrio esmerilado en los lóbulos superiores, que pueden ser de origen inflamatorio. Leve derrame pleural izquierdo y laminar derecho. Leve derrame pericárdico.